Hallazgos: Árbol traqueo-bronquial principal permeable. Cambios postquirúrgicos de lobectomía inferior izquierda. Ha aparecido un nódulo sólido de 2 mm en la língula (imagen 152), puede corresponder a un tapón mucoso. No han aparecido otros nódulos pulmonares de aspecto sospechoso. No se identifica linfonodos mediastínicos ni axilares aumentados de tamaño. Persiste sin cambios el linfonodo retropectoral derecho y el nódulo mamario ipsilateral. Esqueleto torácico sin lesiones de aspecto destructivo ni infiltrativo evidentes. Resto del estudio sin nuevos hallazgos.